Hallazgos:
Tráquea y bronquios principales de calibre normal. Secreciones en el lumen traqueal. En el parénquima no se observan nódulos ni focos de condensación. Discretas opacidades lineales regulares subpleurales en los lóbulos inferiores podrian estar en el contexto de una enfermedad intersticial inicial. Calcificación lineal residual en el lóbulo inferior izquierdo. Grandes vasos de configuración y calibre conservado. No se observan linfonodos hiliares o mediastínicos aumentados de tamaño. Linfonodos mediastínicos calcificados. Linfonodos prominentes en las regiones axilares, con conservación de su hilio graso central normal.

Impresión:
Escasas opacidades reticulares subpleurales bilaterales que pueden estar en el contexto de una enfermedad intersticial inicial. No se observan otras alteraciones significativas.